Informe de TC de tórax
Descripción de hallazgos: Traquea y bronquios principales permeables y de calibre normal. Engrosamiento paredes bronquiales en las regiones centrales de ambos pulmones. No se observan focos de condensación. Bandas lineales que pueden corresponder a bandas residuales o a atelectasias subsegmentarias basales posteriores. No se observa derrame pleural. Grandes vasos de configuración y calibre normal. No se observan linfonodos hiliares o mediastínicos aumentados de tamaño. Corazón aumentado de tamaño. Incidentalmente se observa un nódulo tiroideo derecho de 6 mm. Glándulas suprarrenales normales.
Impresión: Examen sin evidencias de neumonía actual. Corazón aumentado de tamaño. El engrosamiento de paredes bronquiales visualizado puede estar en el contexto de edema intersticial.